TC DE TÓRAX
ANTECEDENTES CLÍNICOS: Estenosis aórtica operada. TAVI. AVE.
HALLAZGOS: Endoprótesis de válvula aórtica bien situada. No se observan trombos. Leve aumento de calibre de la aorta ascendente, mide 40 mm. Placas de ateroma en la pared en el cayado aórtico, sin signos de ulceración o trombos. Endoprótesis de aorta descendente sin variaciones. Persiste el aneurisma de la aorta descendente distal, sin cambios significativos. Se ha resuelto los signos de hemorragia intratrombótica. No se observan signos de complicación. Troncos supraaórticos permeables, de calibre normal, sin evidencia de trombos o placas complicadas. Arteria pulmonar de calibre normal. Corazón sin cambios. Electrodos de estimulación en aurícula y VD. Vía venosa en vena cava superior. Pericardio sin alteraciones. Leve derrame pleural izquierdo y atelectasia del lóbulo inferior. No se observan focos de condensación o nódulos. Enfisema y edema de la región clavicular izquierda.